TC de tórax
Hallazgos: Árbol traqueo-bronquial principal permeable. Pequeño divertículo traqueal de 2 mm en pared posterolateral derecha. No se observa imágenes de condensación ni nódulos. Superficie pleural y pericardio sin alteraciones. Corazón de tamaño normal. Grandes vasos mediastínicos de calibre y trayecto conservados. No se observa linfonodos mediastínicos aumentados de tamaño. Esqueleto torácico sin lesiones óseas traumáticas sin infiltrativas evidentes.
Impresión: Examen sin hallazgos patológicos.